TC de tórax

Hallazgos:
Artefactos de movimiento respiratorio, que degrada la calidad del examen. Adecuado contraste de arteria pulmonar y ramas principales. No se observa defectos de llene sugerentes de trombos. Tronco de la arteria pulmonar de calibre normal, mide 25 mm. Corazón de tamaño conservado, con una relación VD-VI menor de 1. Calcificaciones en el plano valvular aórtico. Leve derrame pericárdico. Leve dilatación de la aorta ascendente hasta 42 mm. Linfonodos mediastínicos de tamaño normal. Vía aérea central permeable. Pulmones disminuidos de volumen. Condensación y atelectasia parcial de los lóbulos inferiores. Leve derrame pleural bilateral.No se observa neumotórax. Calcificación de 2 mm en la cola del páncreas.

Impresión:
Examen sin evidencias de tromboembolismo pulmonar. Condensación y atelectasia parcial de los lóbulos inferiores. Leve derrame pleural bilateral y leve derrame pericárdico. Dilatación de aorta ascendente.